DESCRIPCIÓN DE HALLAZGOS: No se observan defectos de llene en el árbol arterial pulmonar compatibles con trombos. Grandes vasos mediastínicos sin alteraciones. Tronco de la arteria pulmonar de 23 mm de diámetro. Cámaras cardiacas de tamaño conservado, con relación VD/VI < 1. Pericardio sin alteraciones. No se observa linfonodos mediastínicos aumentados de tamaño. Leve derrame pleural izquierdo. Árbol traqueo-bronquial principal permeable. Pulmones hipoinsuflados, sin imágenes de nódulos sospechosos. Fenómenos atelectásicos bibasales, destacando condensación y atelectasia del lóbulo inferior izquierdo. Lesiones líticas de la escápula derecha sin cambios.
IMPRESIÓN: Examen sin evidencias de tromboembolismo pulmonar. Leve derrame pleural izquierdo, asociado a condensación y atelectasia del lóbulo inferior izquierdo.